Descripción de hallazgos:
Árbol traqueo-bronquial principal permeable. Se ha agregado un extenso compromiso pulmonar izquierdo, caracterizado por numerosas imágenes quísticas y cavidades, extensas bronquiectasias y relleno alveolar en el parénquima circundante. Ha aparecido un leve neumotórax izquierdo. Persiste el patrón micronodular al azar bilateral difuso, de mayor cuantía que en estudio previo. Leve derrame pleural izquierdo. Grandes vasos mediastínicos de trayecto y calibre normales. Corazón de tamaño normal. Persisten linfonodos supraclaviculares paratraqueales superiores e inferiores, paravertebrales, prevasculares y retrocrurales aumentados de tamaño, algunos con centro hipodenso, sin variaciones significativas.

Impresión diagnóstica:
Los hallazgos descritos en el pulmón izquierdo son compatibles con compromiso infeccioso necrotizante. Patrón micronodular miliar pulmonar, compatible con TBC, de mayor cuantía que en examen previo. Adenopatías supraclaviculares y mediastínicas bilaterales. Leve hidroneumotórax izquierdo.